Descripción de hallazgos:
Derrame pleural izquierdo laminar, asociado a fenómenos de atelectasia pasiva en el parénquima del lóbulo inferior izquierdo. Finas bandas atelectásicas en el lóbulo inferior derecho. Compromiso enfisematoso en ambos campos pulmonares. No se observan linfonodos mediastínicos aumentados de tamaño. Calcificaciones parietales aórticas. Tronco arterial braquiocefálico derecho alongado y tortuoso, también con abundantes placas calcificadas en sus paredes.